TC de tórax

Hallazgos:
Árbol tráqueo-bronquial principal permeable. Grandes vasos mediastínicos de trayecto y calibre normal. Pulmones bien insuflados, sin imágenes de condensación. Nódulo sólido vascularizado de 20 mm en segmento basal posterior del lóbulo inferior derecho (imagen 178), que genera retracción de la pleura local. En comparación a estudio previo no presenta cambios significativos. No se evidencia otros nódulos. No se observa derrame pleural. No se observa linfonodos mediastínicos aumentados de tamaño. Corazón de tamaño normal. No se observa derrame pericárdico. Bocio heterogéneo con extensión intratorácica paratraqueal derecha.

Impresión diagnóstica:
Control de nódulo pulmonar conocido, sin cambios significativos respecto a estudio previo.